Informe de TC de tórax

Descripción de hallazgos:
Tubo endotraqueal en posición adecuada. Atelectasia de ambos lóbulos inferiores, el derecho se observa además casi completamente condensado, con bronquios dilatados y distorsionados ¿atelectasia cicatricial? En el lóbulo inferior izquierdo se observa algunas bandas atelectásicas subsegmentarias. También se observa algunas bandas atelectásicas en lóbulo medio y língula. El árbol traqueo bronquial principal se observa permeable. Las estructuras vasculares y mediastínicas no presentan alteraciones. No se observan linfonodos mediastínicos aumentados de tamaño. Cámaras cardíacas de tamaño dentro de rangos normales. No se observa derrame pericárdico. No se observa derrame pleural.